Tomografía computada de tórax

Hallazgos:
Tráquea y bronquios permeables. No se observan focos de condensación ni nódulos mayores de 5 mm. Opacidades hipoventilatorias posteriores bilaterales. No se observa derrame pleural. Aorta torácica y arteria pulmonar de calibre conservado. Escasas placas de calcio en el cayado y aorta descendente. En la aorta ascendente no se observan placas cálcicas. Calcificaciones en arterias coronarias. Corazón de tamaño normal. No se observan adenopatías hiliares o mediastínicas. Estructura ósea sin lesiones destructivas o infiltrativas.

Impresión:
Aterosclerosis coronaria.